TC DE TÓRAX

DESCRIPCIÓN DE HALLAZGOS:
Árbol traqueo-bronquial principal permeable. Bandas atelectásicas de ambos segmentos apicales de lóbulos superiores, de aspecto cicatricial. No se identifican nódulos mayores 5 mm. No se observa derrame pleural. Corazón de tamaño normal. Pericardio sin alteraciones. Grandes vasos mediastínicos de trayecto y calibre normal. Dilatación asimétrica de la vena yugular derecha. No se identifican linfonodos mediastínicos mayores de 10 mm. Esqueleto torácico sin lesiones óseas de aspecto agresivo.

IMPRESIÓN:
Examen sin evidencia de diseminación torácica de primario conocido. Lesiones cicatriciales en lóbulos superiores sugerentes de cambios actinicos.